Hallazgos:
Dispositivo de marcapasos en la región torácica anterior izquierda, que produce artefacto metálico y limita la imagen. Vía aérea central permeable. Persiste el compromiso intersticial pulmonar caracterizado por opacidades reticulares de predominio subpleural, bronquiectasias por tracción y algunos quistes, sin cambios significativos. Han aparecido opacidades en vidrio esmerilado, parcheadas, de distribución bilateral, algunas con morfología en árbol en brote, más evidentes en las bases, que pueden estar en contexto inflamatorio infeccioso. Superficies pleurales y pericardio sin alteraciones. Corazón de tamaño aumentado a expensas de la aurícula izquierda y de las cavidades derechas. Placas calcificadas en arterias coronarias. Grandes vasos mediastínicos de trayecto calibre normales. Tronco de la arteria pulmonar de 30 mm de diámetro. No se observa linfonodos mediastínicos aumentados de tamaño. Esqueleto torácico sin lesiones destructivas ni infiltrativas evidentes. Electrodos de marcapasos con extremos distales en aurícula y ventrículo derechos.

Impresión diagnóstica:
Aparición de focos en vidrio esmerilado, parcheados, bilaterales, pueden estar en contexto inflamatorio infeccioso. Resto del estudio sin cambios respecto de estudio previo.